Informe de TC de tórax

Descripción de hallazgos:
Válvula aórtica bicúspide, con rafe entre los senos coronarios derecho e izquierdo. Velos finos no calcificados de movilidad normal. Dilatación de la aorta torácica ascendente y del arco. Aorta descendente torácica de calibre y trayecto conservados. La medidas de la aorta son aproximadamente: Anillo 25 x 18 mm Porción sinusal 38 mm Unión sino tubular 35 mm Aorta ascendente proximal (máximo) 51 mm. (área de 20,37 cm²) Arco aórtico 23,5 mm Istmo aórtico 22,5 mm. Aorta descendente 22 mm. La aurícula derecha presenta un área de 19 cm². Segmentos visibles de los vasos supraaórticos de calibre y trayecto conservados. El VI presenta un diámetro de 42 mm en el diástole y de 20 mm en sístole. La pared septal mide 13 mm y la pared lateral 8 mm. Tronco de la arteria pulmonar de 20 mm de diámetro. Corazón de tamaño normal. Linfonodos mediastínicos de tamaño normal. Superficies pleurales y pericardio sin alteraciones. Árbol traqueo-bronquial principal permeable. Pulmones adecuadamente insuflados, sin imágenes de condensación ni nódulos. Cisura de la vena ácigos como variante anatómica. Esqueleto torácico sin lesiones. En la imagen de abdomen superior se observa disminución difusa de la densidad del hígado y nefrolitiasis izquierda, no obstructiva.

Impresión:
Aorta bicúspide. Dilatación de la aorta ascendente, con diámetro máximo 51 mm. Esteatosis hepática difusa.